Informe de TC de tórax

Hallazgos:
Vía aérea principal permeable. No se observan imágenes de condensación. Algunos nódulos pulmonares bilaterales de hasta 4 mm. No se observa derrame pleural ni neumotórax. Grandes vasos mediastínicos de trayecto y calibre normales, algunas placas de ateroma parcialmente calcificadas parietales aórticas y de troncos supraaórticos. Como variante, la arteria vertebral izquierda se origina del arco aórtico. Corazón aumentado de tamaño, con extensas calcificaciones en el plano valvular mitral. Crecimiento de aurícula izquierda. Linfonodos mediastínicos de tamaño normal. Acuñamiento anterior del cuerpo vertebral dorsal T7. Nódulo tiroideo derecho de 10 mm.

Impresión:
Pequeños nódulos pulmonares bilaterales de naturaleza indeterminada. Cardiomegalia. Valvulopatía mitral. Ateromatosis aórtica y de troncos supraaórticos. Acuñamiento vertebral dorsal.